Informe de TC de tórax
Hallazgos: Artefacto de movimiento respiratorio, que limita la evaluación de las bases pulmonares. Árbol traqueobronquial permeable. Leve engrosamiento de la pared de tráquea y bronquios principales, con algunas calcificaciones, algo nodular en la tráquea distal y presencia de secreciones en el lumen. Nódulo sólido del segmento apical del lóbulo superior izquierdo (Imagen 20, serie 3) ha aumentado de 2 a 4 mm y otro del segmento posterior del lóbulo superior derecho ha aumentado de 2 a 3 mm (imagen 136, serie 2). Nuevo nódulo sólido de 2 mm en segmento superior del lóbulo inferior izquierdo (Imagen 137, serie dos). El nódulo sólido del segmento basal anterior del lóbulo inferior derecho ha disminuido de 8 a 6 mm (imagen 283, serie 2). Trazas de enfisema centrolobulillar. Superficies pleurales y pericardio sin alteraciones. Grandes vasos mediastínicos permeables y de calibre conservado Placas de ateroma parcialmente calcificadas aórticas y en troncos supraaórticos, algunas de superficie irregular en la aorta descendente y en el arco. Corazón de tamaño conservado. No se observa derrame pericárdico. Calcificaciones coronarias. Linfonodos mediastínicos de tamaño normal. Sin lesiones óseas de aspecto destructivo en el tórax. Catéter de quimioterapia, con extremo distal en vena cava superior. No se observa lesiones óseas destructivas. Secuelas de fractura del tercer arco costal anterior izquierdo. Pequeña hernia hiatal. Reservorio de quimioterapia subcutáneo pectoral derecho, con extremo de catéter en vena cava superior.
Impresión diagnóstica: Control de pequeños nódulos pulmonares, con leve aumento de tamaño de dos de ellos, leve disminución de tamaño del basal anterior del LID y aparición de otro en el lóbulo inferior izquierdo. Ateromatosis aortocoronaria.